Hallazgos: Aorta torácica mide 4 cm. en el segmento ascendente, dilatacion fusiforme de aorta descendente, con un calibre maximo de 4.5 cm. a nivel de aurícula izquierda. Se identifica un flap de disección de aspecto cronico que se extiende desde la aorta descendente aproximadamente a 2 cm. caudal al origen de la arteria subclavia izquierda y se extiende 5 cm, bajo el origen de la arteria iliaca interna a izquierda y 2 cms bajo la iliaca interna a derecha. El falso lumen de la disección se encuentra permeable en todos sus segmentos, con algunas imágenes de trombo parietal en el extremo inferior de la aorta torácica descendente y segmento infrarenal. Amplia comunicación interlumen en el istmo aortico que corresponde al sitio de entrada y mide app. 2 cm. El tronco celiaco y la arteria mesenterica inferior se originan del falso lumen. La arteria mesenterica superior, las arterias renales se originan del lumen verdadero. Aneurismas a nivel de la rama gastrica izquierda , de 1 cm. , y de la mesenterica superior, de 1,5 cm. El parenquimograma hepatico, esplenico y renal es homogeneo, no hay signos de isquemia de asas. Los troncos de los vasos supra aórticos se encuentran permeables de calibres normales y sin diseccion. Corazón de tamaño normal no se identifica derrame pericárdico, calcificaciones en relación a la arteria coronaria derecha. Arbol traqueo bronquial permeable y de calibres normales. No se observa derrame pleural ni neumotórax. Pequeños nódulos calcificados uno de 6 mm. en el segmento basal posterior del lóbulo inferior derecho y otro de 4 mm. en el segmento basal posterior del lóbulo inferior izquierdo. Pequeña bula subpleural en el segmento lateral del lóbulo medio, que mide 1 cm. de diámetro máximo.
Impresión diagnóstica: Disección de aorta toraco abdominal tipo B segun clasificacion de Standford. Dilatacion fusiforme de segmento toracico descendente. Aneurismas de ramas viscerales gastrica izquierda y mesenterica superior.